Hallazgos: Árbol traqueo-bronquial principal permeable. En ambas regiones apicales se observa bandas atelectásicas con múltiples nódulos calcificados, asociado a bronquiectasias, de aspecto cicatricial. En segmento basal lateral de lóbulo inferior derecho se observa banda atelectásica con pequeño nódulo calcificado (imagen 191) y leve enfisema centrolobulillar adyacente (imagen 193). En segmento apical derecho se observa nódulo solido triangular de 7 mm de diámetro, con calcificación periférica y bandas parenquimatosas adyacentes (imagen 51). Nódulo calcificado de 3 mm de diámetro en segmento superior de lóbulo inferior izquierdo (imagen 110) No se observa focos de condensación ni derrame pleural. Corazón de tamaño normal. Grandes vasos mediastínicos de calibre y trayecto conservados. No se observa linfonodos mediastínicos mayores a 10 mm. En cuarto arco costal anterior izquierdo se observa imagen secuelar de fractura. Pequeña hernia diafragmática en seno costofrénico lateral izquierdo y posterior derecha con contenido graso.
Impresión: Nódulo solido apical derecho con mayor probabilidad cicatricial. Ambos ápices pulmonares con lesiones de aspecto cicatricial.